TC de tórax

Descripción de hallazgos:
Árbol traqueobronquial principal permeable. Engrosamiento de paredes bronquiales bilateral y secreciones. Leve dilatación bronquial cilíndrica en el lóbulo medio. Leve enfisema paraseptal. Tenues nódulos centrolobulillares menores a 4 mm en ambos lóbulos superiores. Pequeños nódulos sólidos de hasta 3 mm en segmentos apicoposterior del LSI y segmento lateral del LM (imagen 64, 163). Pequeño granuloma calcificado de 3 mm (imagen 180). En segmento basal lateral del lóbulo inferior izquierdo se observa tenues opacidades nodulares con atenuación en vidrio esmerilado centrolobulillares, de aspecto inflamatorio. Bandas atelectásicas subsegmentarias en segmentos anterior del LSD, medial del LM y Língula. Opacidades lineales periféricas en el lóbulo inferior derecho, inespecíficas. Superficies pleurales y pericardio sin alteraciones. Corazón de tamaño normal. Placas calcificadas en coronaria derecha. Placas de ateroma en la pared aórtica. Mínima dilatación a nivel del cayado con un diámetro máximo de 29 mm. Arteria pulmonar de calibre normal No se observan linfonodos mediastínicos mayores a 10 mm. Glándula tiroides aumentada de tamaño, mide hasta 10 mm en su itsmo. Esqueleto torácico sin lesiones de aspecto agresivo ni infiltrativo. Lesión ósea hipodensa subcondral de 13 mm con bordes escleróticos en cabeza humeral derecha, de aspecto no agresivo. Calcificaciones pancreáticas.

Impresión:
Leves cambios inflamatorios-infecciosos de la vía aérea distal en el lóbulo inferior izquierdo. Leve enfisema pulmonar paraseptal y micronódulos centrolobulillares en contexto de bronquiolitis respiratoria asociada al hábito del tabaco. Ateromatosis cálcica aortocoronaria. Mínima dilatación en el cayado aórtico.